INFORME DE TC DE TÓRAX

HALLAZGOS:
Vía aérea principal permeable. Leve enfisema paraseptal. No se observa imágenes de condensación ni nódulos sospechosos. Pequeño nódulo calcificado de 2 mm basal derecho (imagen 193), benigno. No se identifica derrame pleural. Corazón de tamaño aumentado, con dilatación de las cámaras izquierdas. Ateromatosis coronaria, del anillo valvular mitral y de los velos aórticos. No se observa derrame pericárdico. Grandes vasos mediastínicos permeables, de trayecto y calibre normales. El tronco de la arteria pulmonar, mide 29 mm. Ateromatosis aórtica y de vasos supraaórticos. No se observa linfonodos mediastínicos mayores de 10 mm. Se identifica tres masas con densidad de partes blandas a ambos lados de la pared torácica posterior, que determinan osteolisis de los arcos costales posteriores adyacentes e invasión del plano muscular vecino, se extienden al tejido adiposo extrapleural. La de mayor tamaño a izquierda en el arco costal 10º izquierdo, mide 76 x 46 x 69 mm en sus diámetros transverso, anteroposterior y cefalocaudal, respectivamente. Osteopenia difusa y una pequeña lesión esclerótica en el 4° arco costal anterolateral derecho. Fractura y esclerosis con acuñamiento anterior del cuerpo vertebral T11.

IMPRESIÓN:
Lesión esclerótica en el 4° arco costal derecho, inespecífica de características no agresivas. Fractura del cuerpo vertebral T11. Leve enfisema paraseptal. Cardiomegalia leve. Ateromatosis aortocoronaria y vasos supraaórticos.